TC DE TÓRAX
HALLAZGOS: Árbol tráqueo-bronquial principal permeable. Pulmón derecho disminuido de volumen, con atelectasia parcial del segmento medial del lóbulo medio y porciones mediales del lóbulo superior derecho, posiblemente post actínica. Bandas atelectásicas bibasales. No se observa imágenes de condensación. Nódulos de 5 mm en el segmento superior del lóbulo inferior izquierdo (imágenes 146 y 155). Nódulo de 5 mm en el segmento basal posterior izquierdo (imagen 184), nódulo de 3 mm paracisural izquierdo (imagen 131). Leve derrame pleural derecho. Corazón de tamaño normal. Pericardio sin alteraciones. Grandes vasos mediastínicos de trayecto y calibre conservado. Ateromatosis aorto-coronaria. Prótesis esofágica del tercio medio, permeable, con escaso contenido líquido y gas periprotésico a izquierda, en el tercio superior e inferior. Engrosamiento parietal difuso del tercio medio del esófago, compatible con neoplasia conocida. Pequeña hernia hiatal por deslizamiento. No se observa linfonodos mediastínicos, supraclaviculares ni axilares aumentados de tamaño. Calcificaciones y cambios de aspecto postratamiento en mama derecha. Lesiones líticas y blásticas en vértebras dorsales, arcos costales, clavículas y escápulas.
IMPRESIÓN: Engrosamiento parietal de esófago medio neoplásico, con prótesis esofágica in situ. Nódulos pulmonares izquierdos, de naturaleza indeterminada. Leve derrame pleural derecho. Ateromatosis aorto-coronaria. Múltiples lesiones líticas y blásticas en esqueleto torácico, de aspecto secundario. Pequeña hernia hiatal.